TOMOGRAFÍA COMPUTADA DE TÓRAX
HALLAZGOS: Árbol tráqueo-bronquial principal permeable. Disminución de volumen pulmonar derecho, con ascenso del hemidiafragma ipsilateral y atelectasia pasiva de los segmentos basales del lóbulo inferior. Múltiples nódulos sólidos bilaterales, de distinto tamaño y distribución al azar, el mayo de 7 mm en segmento superior de LID. No se observa derrame pleural. Grandes vasos mediastínicos de trayecto normal. Tronco de arteria pulmonar de 33 mm, Aorta ascendente 28 mm, aorta descendente 25 mm. Placas ateromatosas arterias coronarias y en aorta, algunas de aspecto vulnerable en aorta descendente. Corazón algo aumentado de tamaño, con crecimiento de la AI y adelgazamiento de la pared septal apical del ventrículo izquierdo asociado a imagen lineal hipodensa, posiblemente secuelar isquémica. No se observa trombos. Linfonodos cervicales inferiores izquierdos, laterales a la vena yugular interna, de hasta 18 mm. Aumento de volumen del plano muscular de la pared torácica lateral inferior derecha, asociado a edema del tejido adiposo subcutáneo.
IMPRESIÓN: Múltiples nódulos pulmonares, compatibles con implantes secundarios. Signos de hipertensión pulmonar. Adenopatías cervicales inferiores izquierdas. Ateromatosis calcica de la aorta y arterias coronarias. Dilatación de aurícula izquierda y posibles secuelas isquémicas en VI.